TC de tórax
Descripción de hallazgos: Arbol traqueo-bronquial principal permeable. Persiste engrosamiento de la pared de los bronquios principales, más acentuado en el segmento apical del LSD. Múltiples nódulos y masas pulmonares bilaterales de distribución difusa, ninguno de ellos con cambios significativos de tamaño respecto a examen previo. Se observa aumento de la cavitación de algunas de estas lesiones, en particular de las ubicadas en la língula y en el segmento ápico posterior del LSI. Superficies pleurales y pericardio sin alteraciones. Corazón de tamaño normal. Grandes vasos mediastínicos de calibre conservado. Como variante anatómica se observa arteria subclavia derecha aberrante retroesofagica. Linfonodos mediastínicos e hiliares de tamaño normal. Esqueleto torácico sin alteraciones.
Impresión: Múltiples nódulos pulmonares, algunos cavitados, estables en número y tamaño respecto a examen previo. En el contexto de AR activa, considerar nodulos necrobióticos dentro de los diagnósticos diferenciales.